Descripción de hallazgos: Examen técnicamente limitado por artefacto movimiento e insuflación parcial de los pulmones.. Árbol traqueo-bronquial principal permeable. Opacidades en vidrio esmerilado difuso en ambos campos pulmonares de predominio en las bases pulmonares. No se identifican condensaciones pulmonares. Atelectasia pasiva de segmentos posteriores de ambas bases pulmonares. No se identifican nódulos pulmonares mayores de 5 mm de diámetro. Derrame pleural bilateral moderado. Pericardio fino. Corazón de tamaño aumentado. Ateromatosis aórtico-coronaria difusa. Grandes vasos mediastínicos de trayecto y calibre normales. No se observan linfonodos mediastínicos aumentados de tamaño. Linfonodo hiliar derecho de 10 mm de diámetro en el eje menor. Nódulo tiroideo sólido derecho de aproximadamente 12 mm de diámetro. Esqueleto torácico con cambios degenerativos y sin lesiones traumáticas ni infiltrativas evidentes.
Impresión: Derrame pleural bilateral moderado. Opacidades en vidrio esmerilado difuso de predominio en ambas bases pulmonares que podrían estar en contexto de hipoinsuflación y artefacto de movimiento. Cardiomegalia. Adenopatía hiliar derecha. Ateromatosis aórtico coronaria difusa. Nódulo tiroideo derecho, que se sugiere estudiar dirigidamente con ecografía.